TC de tórax
Descripción de hallazgos: Adecuado contraste de la arteria pulmonar y sus ramas, no se identifica defectos de llene sugerente de trombos. Tronco de la arteria pulmonar de calibre normal. Corazón de tamaño normal, no se observa derrame pericárdico. Aorta torácica permeable y de calibre normal, así como los troncos supraaórticos. No se observa colecciones mediastínicas. Aumento de densidad de las partes blandas de la región cervical inferior, con extensión al mediastino superior, con algunas burbuja de gas, en contexto postquirúrgico, drenaje en el espesor de las partes blandas cervicales inferiores derechas. No se observaron adenopatías ni derrame pleural. Vía aérea principal permeable, con secreciones en el lumen de la tráquea. Atelectasia parcial de los segmentos basales de los lóbulos inferiores, mayor a derecha. Imágenes en banda también de aspecto atelectásico en el lóbulo medio. Sin lesiones óseas de carácter destructivo.
Impresión diagnóstica: Sin evidencia de tromboembolismo pulmonar. Atelectasias bibasales. Cambios de aspecto postquirúrgico cervicales inferiores.